Tomografía computada de tórax
Hallazgos: Tubo traqueal bien posicionado. Tráquea y bronquios principales permeables, el bronquio fuente derecho presenta secreciones en el lumen que lo ocupan parcialmente. Focos de condensación que comprometen los segmentos basales de ambos lóbulos inferiores a derecha con un área hipodensa central que parece corresponder a un foco de respeto más que a una cavitación. Corazón aumentado de tamaño, calcificaciones en las arterias coronarias. No hay alteraciones pericárdicas. Aorta torácica de calibre normal, arteria pulmonar de calibre conservado. Esófago torácico con una sonda en su interior la cual tiene el extremo distal dirigido al abdomen, no presenta otras alteraciones. No se observa derrame pleural.
Impresión diagnóstica: Focos de condensación de ambos lóbulos inferiores compatible con neumonia, ocupación mucosa parcial del bronquio fuente derecho. Ateromatosis coronaria.